Informe de TC de tórax

Hallazgos:
Traquea y bronquios permeables. Tubo de traqueal bien situado. Leve derrame pleural bilateral. Condensación y atelectasia en ambos lóbulos inferiores, mayor a izquierda, sin evidencias de necrosis en su espesor. Aumento de atenuación en vidrio esmerilado en el segmento superior del lóbulo inferior izquierdo. En el lóbulo superior izquierdo se ha hecho evidente un foco de condensación de morfología nodular y contornos parcialmente delimitados, de 2.6 cm. Leve neumotórax derecho. Tubo de drenaje pleural con extremo en el ápice del hemitórax derecho. Grandes vasos mediastínicos de trayecto y calibre normal. Corazón de tamaño normal. Leve cantidad de líquido pericárdico. Linfonodos hiliares y mediastínicos levemente aumentados de tamaño. Abundante ascitis.

Impresión:
Hidroneumotórax derecho leve. Leve derrame pleural izquierdo. Condensación y atelectasia en los lóbulos inferiores. Aparición de un foco de condensación de morfología nodular en el lóbulo superior izquierdo. Dentro de los diagnósticos histológicos se puede mencionar infección por hongos. Leve derrame pericárdico.